Descripción de hallazgos:
Vía aérea central permeable. No se observan focos de condensación ni nódulos sospechosos. Pequeña opacidad nodular adyacente a la cisura izquierda, con las características de un linfonodo intrapulmonar. Superficies pleurales sin alteraciones. Corazón de tamaño normal. No se observa derrame pericárdico. Grandes vasos mediastínicos de trayecto y calibre normales. Pequeña placa de ateroma cálcica en el arco aórtico. No se observan adenopatías mediastínicas, hiliares ni axilares. No se identifican lesiones infiltrativas evidentes en el esqueleto torácico. Fractura con aplastamiento de la plataforma superior del cuerpo vertebral de T9. Secuelas de fracturas consolidadas del 9º y 10º arcos costales posteriores izquierdos. Cambios degenerativos multisegmentarios.

Impresión:
Fractura del cuerpo vertebral de T9 y secuelas de fracturas costales izquierdas. Mínima ateromatosis aórtica.